Informe de TC de tórax
Descripción de hallazgos: Aorta torácica de calibre normal en todos sus segmentos. Presenta numerosas placas ateromatosas mixtas, con moderado compromiso del arco y aorta descendente. Aorta tubular ascendente de diámetro normal y sin calcificaciones parietales, mide 29 mm. Cambios postquirúrgicos de cirugía de revascularización miocárdica. Botón coronario a la circunfleja desde aorta tubular y LIMA a DA. Origen habitual de la arteria subclavia izquierda, con numerosas placas ateromatosas mixtas. En particular se identifica una placa hipodensa en su tercio proximal que muestra una estenosis focal significativa que impresiona mayor al 90% del lumen vascular, con diámetro mínimo de 2 mm y una extensión de 4 mm. Placa ateromatosa polipoidea en su tercio medio. Oclusión desde el origen de la arteria vertebral izquierda. La carótida común izquierda nace desde el tronco arterioso braquiocefálico derecho como variante anatómica , observándose ambas permeables y de calibre normal, con algunas calcificaciones parietales. Arteria subclavia derecha permeable, sin estenosis significativas. Diámetros aproximados de la raíz de aorta torácica son: Anillo de 20 x 16 mm, región sinusal 26 x 27 x 27 mm, unión seno tubular 24 mm, aorta ascendente máximo 29 mm, arco 20 x 17 mm, istmo torácico (región de menor calibre) 15 x 18 mm, aorta torácica descendente proximal 18 mm, aorta torácica distal 17 mm y aorta a nivel del diafragma 16 mm. Tronco de la arteria pulmonar de calibre normal. Corazón de tamaño normal. Numerosas calcificaciones en vasos coronarios y algunas en el plano del anillo mitral. Superficies pleurales y pericardio sin alteraciones. Vía aérea central permeable. No se observan focos de condensación ni nódulos pulmonares sospechosos mayores de 5 mm. Opacidades de aspecto atelectásico en el aspecto basal y posterior de ambos lóbulos inferiores. Discreta engrosamiento liso de los septos, de aspecto congestivo. No identifico adenopatías mediastínicas. Esqueleto torácico sin lesiones de carácter agresivo. Suturas de esternotomía continuas. En segmentos visibles del abdomen se observa dilatación de la vía biliar intra y extrahepática, que mide hasta 18 mm en el hepatocolédoco, no identificando factor obstructiva evidente.
Impresión: Severa estenosis de la arteria subclavia izquierda en su tercio proximal. Signos de oclusión de arteria vertebral izquierda desde su origen. Cambios postquirúrgicos de revascularización miocárdica. Moderada ateromatosis mixta de la aorta torácica.